Tomografía computada de tórax

Hallazgos:
Árbol traqueo-bronquial principal permeable. Nódulo pulmonar de 7 mm en el segmento anterior del lóbulo superior derecho (imagen 91). Nódulos de 6 y 5 mm en el segmento apicoposterior del lóbulo superior izquierdo (imágenes 8 y 25). Atelectasia segmentaria de los segmentos basales del lóbulo inferior derecho. Derrame pleural derecho leve - moderado, de contornos tenuemente lobulados, y asociado a discreto hiperrealce pleural parietal, puede estar en contexto de un derrame pleural complicado. No se observa derrame pleural a izquierda. Corazón de tamaño normal. Válvula aórtica con calcificaciones en sus velos. Grandes vasos mediastínicos de trayecto y calibre normales. Tronco de la arteria pulmonar de 30 mm de diámetro. Adenopatías paratraqueales inferiores derechas, hiliares derechas y pericardiofrénicas de hasta 13 mm, posiblemente reactivas. Esqueleto torácico sin lesiones traumáticas ni infiltrativas evidentes.

Impresión:
Derrame pleural derecho leve - moderado, con signos que pueden loculacion. Atelectasia parcial del lóbulo inferior derecho. Adenopatías mediastínicas derechas, posiblemente reactivas. Nódulos pulmonares bilaterales de naturaleza indeterminada.